Informe de TC de tórax
Hallazgos: Árbol traqueo-bronquial principal permeable. Cambios postquirúrgicos de neumonectomía superior derecha. Incremento de tamaño de los nódulos y masas pulmonares bilaterales. A modo de ejemplo, las lesiones de mayor tamaño son una masa de 31 mm en el segmento superior del lóbulo inferior izquierdo (imagen 214) y un nódulo de 20 mm en el lóbulo inferior derecho (imagen 94), las cuales en examen previo medían 25 y 14 mm respectivamente. No se han agregado nuevas lesiones nodulares pulmonares de tamaño significativo. La gran adenopatía paratraqueal superior derecha de 32 x 22 mm en sus ejes axiales mayores no muestra incremento significativo de tamaño. Esta lesión contacta ampliamente la pared lateral derecha de la tráquea, sin identificar un plano de clivaje. Los restantes linfonodos mediastínicos no presentan incremento de tamaño. Lesión ósea destructiva a nivel de T5 - T6, que compromete los cuerpos vertebrales y sus elementos posteriores, así como sus respectivos arcos costales posteriores derechos e infiltra las partes blandas de la pared torácica adyacente y la pleura. Esta lesión, de difícil estimación de tamaño, mide 68 mm x 43 mm aproximadamente e impresiona que sin variación significativa. El foco de condensación adyacente a la lesión infiltrativa de la pared, ha aumentado levemente de tamaño y muestra broncograma aéreo. No se observa derrame pleural. Corazón de tamaño normal. Calcificaciones en vasos coronarios. Aorta torácica de calibre normal, con placas calcificadas parietales. Arteria pulmonar de calibre normal, no identificando defectos de llene en sus ramas proximales evaluables. Troncos vasculares supraaórticos permeables, con algunas placas ateromatosas. Reservorio de quimioterapia en región pectoral izquierda, con extremo distal del catéter en vena cava superior.
Impresión: Control Ca de recto, con aumento de tamaño de las lesiones pulmonares metastásicas respecto control previo. Adenopatía paratraqueal derecha y extensa lesión ósea destructiva de la pared torácica posterior derecha, sin incrementos significativos de tamaño. Ateromatosis aortocoronaria y de vasos supraaórticos. Resto sin cambios.